Descripción de hallazgos: La masa mediastínica infiltrativa se ha mantenido estable, mide aproximadamente 93 x 43 mm y no presenta variaciones morfológica significativas respecto a examen previo. Se ha resuelto el derrame pleural derecho. No se observa nuevas lesiones hiliares o mediastínicas. Tráquea y vía aérea central permeable. Se ha hecho evidente compromiso pulmonar difuso, caracterizado fundamentalmente por opacidad en vidrio esmerilado, que se distribuye con mayor compromiso en los lóbulos superiores, especialmente a derecha. No hay derrame pericárdico. El resto de los planos no muestra variaciones significativas.
Impresión: Masa mediastínica de aspecto infiltrativo, sin variación con respecto a examen previo. Se ha resuelto derrame pleural derecho. Se ha hecho evidente compromiso pulmonar difuso con opacidad en vidrio esmerilado, hallazgo predominante, que plantea daño pulmonar por drogas, hemorragia alveolar y edema pulmonar como principales posibilidades diagnósticas.